Descripción de hallazgos: Vía aérea principal permeable, con algunas secreciones en el lumen de la tráquea. No se observa focos de condensación ni nódulos pulmonares sospechosos. No se observa derrame pleural. Grandes vasos de calibre normal. Calcificaciones aisladas en aorta ascendente. Corazón de tamaño normal. Linfonodo prevascular de 10 mm en el eje menor. Restantes linfonodos mediastínicos de tamaño normal. Esqueleto torácico sin lesiones destructivas.
Impresión diagnóstica: Adenopatía mediastínica, inespecífica.